TC de tórax

Descripción de hallazgos:
Árbol traqueo-bronquial principal permeable. Escasas secreciones en tráquea. No se observa imágenes de condensación ni nódulos sospechosos. Leve enfisema centrolobulillar y paraseptal en lóbulos superiores de predominio derecho. Fino retículo bibasal, mayor a derecha, inespecífico. Superficie pleural y pericardio sin alteraciones. Corazón de tamaño normal. Grandes vasos mediastínicos de calibre y trayecto normales. Ateromatosis cálcica de aorta y en arterias coronarias. Linfonodo paratraqueal inferior derecho de 8 mm con centro graso, sin variaciones con estudio previo. No se observa otros linfonodos mediastínicos ni axilares aumentados de tamaño. Esqueleto torácico sin lesiones traumáticas ni infiltrativas evidentes. Pequeña hernia diafragmática posterior izquierda con contenido adiposo.

Impresión diagnóstica:
Leve enfisema pulmonar. Escaso retículo bibasal de carácter inespecífico.